Descripción de hallazgos: Condensación de gran parte del lóbulo medio y el lóbulo inferior derecho, con broncograma aéreo. En el lóbulo medio se asocia a disminución de atenuación del parénquima. Moderado derrame pleural derecho tabicado, con engrosamiento pleural asociado, que sugiere un empiema. Condensación en segmentos basales posteriores del lóbulo inferior izquierdo. Foco de vidrio esmerilado en el lóbulo superior izquierdo, peribronquial y periférico. No se observan nódulos pulmonares sospechosos. Granuloma calcificado izquierdo. Grandes vasos de trayecto y calibre conservado. Corazón de tamaño normal. Discreta cantidad de líquido pericárdico. Electrodos marcapasos. Linfonodos mediastínicos e hiliares levemente aumentados de tamaño. Tubo de traqueostomía bien posicionado. Granulomas calcificados esplénicos. Quistes renales izquierdos.
Impresión: Condensación pulmonar principalmente a derecha con aspecto de neumonía. Derrame pleural derecho tabicado que puede corresponder a un empiema.